Descripción de hallazgos:
Aorta torácica de calibre y trayecto conservado en todos sus segmentos. Medidas de la aorta: Segmento Medida (mm) Anillo valvular aórtico 29 Porción sinusal 28 Unión sino-tubular 28 Aorta ascendente proximal 27 Aorta ascendente distal 25 Arco aórtico transverso 23 Arco aórtico distal 22 Istmo 21 Aorta descendente 22 Aorta infradiafragmática 19 Aorta a la altura del tronco celíaco 19 Aorta a la altura de la arteria mesentérica superior 18 Aorta a la altura de las arterias renales 14 Aorta infrarrenal 16 Tronco de la arteria pulmonar de 23 mm de diámetro. Corazón de tamaño normal. Linfonodos mediastínicos de tamaño normal. Superficies pleurales y pericardio sin alteraciones. Árbol traqueo-bronquial principal permeable. Pulmones adecuadamente insuflados, sin imágenes de condensación ni nódulos. Esqueleto torácico sin lesiones.

Impresión:
Examen sin hallazgos de carácter significativo.